Tomografía computada de tórax

Hallazgos:
Vía aérea central permeable. Atelectasia pasiva de los segmentos basales de ambos lóbulos inferiores, mayor a derecha, en relación a derrame pleural, que es de moderada cuantía a derecha y leve a izquierda, sin evidencias de loculación en este estudio no contrastado. No se demostró adenopatías mediastínicas. Aorta torácica, con moderada calcificación al igual que las arterias coronarias. Corazón de tamaño normal. Moderado derrame pericárdico. Leve enfisema pulmonar, asociado a opacidad reticular periférica. No se demostró bronquiectasias. Las imágenes de abdomen superior muestran cálculos en la vesícula.

Impresión:
Colelitiasis. Moderado derrame pericárdico. Ateromatosis aortocoronaria. Derrame pleural bilateral mayor a derecha, con atelectasia pasiva basal asociada. Leve enfisema pulmonar asociado a discreta fibrosis.